Tomografía computada de tórax
Hallazgos: Tráquea y bronquios principales permeables. Pequeño foco de condensación en el segmento posterior del lóbulo superior derecho con los fenómenos de bronquiolitos adyacente. Nódulo calcificado de 2 mm en lóbulo superior derecho. No observo adenopatías mediastínicas. Corazón y grandes vasos de calibre y trayecto normales. Ganglios de hasta 8 mm en ubicación paratraqueal inferior y ventana aorto pulmonar. Calcificaciones de arterias coronarias. No observo otras lesiones óseas.
Impresión: Pequeño foco de condensación con bronquiolitis adyacente en el lóbulo inferior derecho, probablemente de origen infeccioso. Pequeño nódulo pulmonar indeterminado en lóbulo inferior derecho. Ateromatosis coronaria.